Tomografía computada de tórax

Hallazgos:
Árbol traqueo-bronquial principal permeable. Ascenso del hemidiafragma izquierdo. Pulmones sin imágenes de condensación. Opacidad nodular en vidrio esmerilado de 5 mm en el LSD (imagen 152) y opacidad nodular de 3 mm en la língula (imagen 223). No se observa nódulos sospechosos. Pequeño quiste aéreo de 6 mm en el lóbulo superior izquierdo. Superficies pleurales y pericardio sin alteraciones. Corazón de tamaño de normal. Grandes vasos mediastínicos de trayecto y calibre normales. Escasas placas de ateroma calcificadas aórticas. No se observa linfonodos mediastínicos aumentados de tamaño. Esqueleto torácico sin lesiones traumáticas ni infiltrativas evidentes. Reservorio de quimioterapia en región pectoral derecha con extremo distal en vena cava superior.

Impresión diagnóstica:
Sin hallazgos significativos.